Tomografía computada de tórax
Descripción de hallazgos: Examen técnicamente adecuado, con buena opacificación de la arteria pulmonar y sus ramas. No se observan defectos de llene en el árbol arterial pulmonar compatibles con trombos. Tronco de la arteria pulmonar de 35 mm de diámetro. Cámaras cardiacas aumentadas de tamaño, con relación VD/VI < 1. Grandes vasos mediastínicos sin alteraciones. La aorta ascendentre mide 37 mm. Adenopatías mediastínicas hasta 14 mm (subpulmonar). Superficies pleurales y pericardio sin alteraciones. Árbol traqueo-bronquial principal permeable. Pulmones adecuadamente insuflados. Se observan 4 nódulos pulmonares irregulares, que impresionar traccionar el parénquima adyacente , algunos de ellos en íntimo contacto con la pleura. Se ubican en el segmento anterior del lóbulo superior derecho (11 mm), segmento superior del lóbulo inferior derecho (16 mm), segmento basal posterior del lóbulo inferior derecho (11 mm) y basal posterior del lóbulo inferior izquierdo (12 mm) Se observan 3 nódulos subpleurales adosados, en el lóbulo superior derecho de hasta 8 mm. Esqueleto torácico sin lesiones.
Impresión: Examen sin evidencias de tromboembolismo pulmonar. Dilatación del tronco de la arteria pulmonar, compatible con hipertensión pulmonar. Cardiomegalia. Adenopatías mediastínicas. Nódulos pulmonares bilaterales según lo descrito, de naturaleza indeterminada.